TC de tórax
Descripción de hallazgos: Leve artefacto de movimiento cardiaco y adquisición en espiración. Adecuada opacificación de la arteria pulmonar y sus ramas. En la arteria para el lóbulo inferior derecho se identifica defecto de llene endoluminal, central, el cual distiende el vaso, compatible con trombo agudo. Se identifican imágenes similares en la arteria para el segmento basal posterior del lóbulo inferior izquierdo y língula. Corazón de tamaño conservado. Relación VD/VI es menor a uno. El tronco de la arteria pulmonar es de calibre conservado y la aorta ascendente mide 33 mm. Derrame pleural derecho de moderada cuantía, con densidad líquida, el cual impresiona locularse hacia su aspecto superior, asociado a atelectasias pasivas en el lóbulo superior e inferior derechos Discreto realce pleural derecho. No se identifica derrame pericárdico. Árbol traqueo-bronquial principal permeable con presencia de tubo de traqueostomía a 34 mm de la carina, improntando discretamente la pared postero-lateral derecha de la traquea. Extenso foco de relleno alveolar en lóbulo inferior derecho, asociado a imágenes en vidrio esmerilado, con una área periférica del parénquima mal delimitada que no capta contraste en adquisición tardía. Engrosamiento septal en los segmentos basales del lóbulo inferior derecho. Vidrio esmerilado parchado pulmonar izquierdo, que puede ser de origen hipoventilatorio. No se identifican lesiones óseas destructivas en el presente estudio. Catéter venoso yugular derecho con su extremo distal en vena cava superior. Trombosis de vena yugular izquierda con extensión a segmento proximal de vena cava superior, ya visualizado en examen previo. Linfonodo paratraqueal derecho de 12 mm. Sonda enteral avanzada a abdomen.
Impresión diagnóstica: Tromboembolismo pulmonar agudo lobar y segmentario bilateral, sin signos de sobrecarga de cavidades derechas. Foco de relleno alveolar del LID, sugerente de infarto - hemorragia pulmonar. Derrame pleural derecho de moderada cuantía, con signos de loculación. Trombosis de la vena yugular izquierda y vena cava superior, ya visualizado en examen previo.